Informe de TC de tórax
Antecedentes clínicas de disnea. Ca metastásico con primario desconocido.. Hallazgos. Se explora dirigidamente el territorio de la arteria pulmonar y ramas principales. Todos los vasos presentan calibre normal, sin defectos endoluminales sugerentes de tromboembolismo. Tráquea y bronquios permeables. Moderado - Severo derrame pleural derecho y leve izquierdo. Atelectasias segmentaria en lóbulo medio y lóbulo inferior derecho, y subsegmentarias en lóbulo inferior izquierdo. Masas y nódulos pulmonares bilaterales, probablemente sólida, de hasta 56 cm la mayor ubicada en el segmento anterior del lóbulo superior derecho. Algunas contactando con pleura visceral. No se observa invasión de pared torácica categórica. En cortes basales de abdomen se identifican pequeños nódulos pleurales bilaterales de hasta 9 mm. Corazón de tamaño normal. No se observa derrame pericárdico. Calcificación en arterias coronarias. Aorta de calibre y trayecto normales, con placas de ateromas calcificadas en el cayado. Pequeñas adenopatías subpleurales posterior de 5 mm a izquierda. Se identifican adenopatías pericardio frénica derecha del 10 mm y pequeña adenopatía periesofágica de 7 mm. No se identifican lesiones óseas destructivas. Tiroides no visualizada.
Impresión diagnóstica: Examen sin evidencias de tromboembolismo pulmonar. Masas y nódulos pleurales bilaterales de aspecto neoplásico. Derrame pleural bilateral, mayor a derecha. Pequeños nódulos pleurales derechos de carácter secundario. Pequeñas adenopatías subpleurales y en mediastino probablemente compromiso por su enfermedad base. Ateromatosis aortocoronaria.